Tomografía computada de tórax
Hallazgos: Árbol traqueo-bronquial principal permeable. Bandas atelectásicas bibasales. Escasas áreas de vidrio esmerilado parcheados peribroncovasculares mayor en base derecha. Pulmones adecuadamente insuflados, sin imágenes de condensación. Opacidad nodular 4 mm en el segmento anterior del LSD (imagen 97). Superficies pleurales y pericardio sin alteraciones. Corazón de tamaño normal. Grandes vasos mediastínicos de trayecto y calibre normales. No se observan linfonodos mediastínicos aumentados de tamaño. Esqueleto torácico sin lesiones traumáticas ni infiltrativas evidentes.
Impresión: Escaso componente en vidrio esmerilado que puede corresponder a proceso inflamatorio..